Tomografía computada de tórax

Hallazgos:
Examen técnicamente adecuado, con buena opacificación de la arteria pulmonar y sus ramas. No se observan defectos de llene en el árbol arterial pulmonar compatibles con trombos. Tronco de la arteria pulmonar de 21.5 mm de diámetro. Cámaras cardiacas de tamaño conservado, con relación VD/VI < 1. Leve derrame pericárdico. Grandes vasos mediastínicos sin alteraciones. No se observan linfonodos mediastínicos aumentados de tamaño. Secreciones en tráquea. Tubo endotraqueal con extremo distal a 35 mm de la carina. Derrame pleural bilateral, moderado derecha y leve a izquierda. Atelectasias segmentarias de ambos lóbulos inferiores. No se observa imágenes de condensación en parénquima evaluable ni nódulos sospechosos. Sonda enteral con extremo distal avanzada abdomen. Esqueleto torácico sin lesiones.

Impresión diagnóstica:
Examen sin evidencias de tromboembolismo pulmonar. Derrame pleural bilateral, moderado a derecha y leve a izquierda, asociado a atelectasias segmentarias bibasales. Leve derrame pericárdico.